TOMOGRAFÍA COMPUTADA DE TÓRAX

HALLAZGOS:
Árbol traqueobronquial principal permeable. Pulmones sin imágenes de condensación ni nódulos. Superficies pleurales y pericardio sin alteraciones. Corazón de tamaño normal. Calcificaciones coronarias. Grandes vasos mediastínicos de trayecto normal. La arteria pulmonar mide 31 mm. No se identifica linfonodos mediastínicos aumentados de tamaño. Esqueleto torácico sin lesiones. Disminución difusa de la densidad hepática.

IMPRESIÓN:
Leve dilatación de la arteria pulmonar. Ateromatosis coronaria. Esteatosis hepática difusa.